Tomografía computada de tórax
Descripción de hallazgos: Examen técnicamente adecuado, con buena opacificación de la arteria pulmonar y sus ramas. Defecto de llenado central en la arteria pulmonar derecha, con extensión a la arteria lobar superior e interlobar y a sus respectivas ramas segmentarias y lobares. También se observan defectos de llenado en las ramas para segmentos apicoposterior y lingular del LSI y en ramas para segmento superior y basales del LII. Todos estos defectos son compatibles con trombos agudos. Cámaras cardíacas con crecimiento ventricular derecho y relación VD/VI > 1. Tronco de la arteria pulmonar de 31 mm de diámetro. El resto de los grandes vasos mediastínicos son de trayecto y calibre normal. No se observan linfonodos mediastínicos aumentados de tamaño. Superficies pleurales y pericardio sin alteraciones. Árbol traqueo-bronquial principal permeable. Pulmones adecuadamente insuflados, sin imágenes de condensación, opacidades en vidrio esmerilado ni nódulos. Trazas de enfisema centrIlobular en ápice pulmonar izquierdo. Lesiones escleróticas en el manubrio esternal y en cuerpos vertebrales C4 y C7, inespecíficas. Esteatosis hepática. Severa hidronefrosis izquierda con adelgazamiento cortical renal, similar al estudio del 2019.
Impresión diagnóstica: Tromboembolismo pulmonar agudo de rama principal y segmentario bilateral, con signos de sobrecarga ventricular derecha. Dilatación del tronco de la arteria pulmonar. Esteatosis hepática. Severa hidronefrosis izquierda con atrofia renal, sin cambios.